TC DE TÓRAX
HALLAZGOS: Árbol tráqueo-bronquial principal permeable. No se observan imágenes de condensación. Pequeño nódulo de 3 mm en el segmento basal anterior del lóbulo inferior derecho (imagen 173). Granuloma calcificado en el segmento superior del lóbulo inferior izquierdo (imagen 156). Superficies pleurales y pericardio sin alteraciones. No se observa derrame pleural. Grandes vasos mediastínicos de trayecto y calibre normal. Algunas placas ateromatosas calcificadas de la aorta y los vasos supraaórticos. Corazón de tamaño normal. Adenopatía de 6 mm en la cadena mamaria interna izquierda. Lesión lítica de borde esclerótico en la región lateral de la cuarta costilla izquierda de 14 mm de diámetro, asociado a leve tejido de partes blandas que realza con contraste. Cambios degenerativos de la columna dorsal. Nódulo de 13 mm en el plano epidérmico dorsal posterior derecho, a la altura del arco posterior de la décima costilla. Lesión hepática en los segmentos IV y V, de contornos mal definidos, con realce heterogéneo con contraste, asociado a múltiples adenopatías del hilio hepático y signos de carcinomatosis peritoneal, con ascitis moderada.
IMPRESIÓN: Lesión lítica de la cuarta costilla izquierda, con algunos signos de benignidad, sin embargo dado el contexto no es posible descartar una metástasis. Lesión hepática de aspecto neoplásico. ¿Vesicular? Signos de carcinomatosis peritoneal. Ateromatosis aórtica y de los vasos supraaórticos.